Tomografía computada de tórax
Hallazgos: Persisten los cambios cicatriciales con bronquiectasias en los lóbulos superiores y algunas imágenes secuelares-fibrosas periféricas en los lóbulos inferiores. Se han resuelto algunas opacidades en vidrio esmerilado de aspecto inflamatorio que se observaban en estudio anterior. No se han agregado nódulos ni focos de condensación. Superficies pleurales normales. Corazón y grandes vasos sin cambios. Aterosclerosis aórtica y coronaria. Linfonodos hiliares y mediastínicos de tamaño normal. Estructura ósea sin alteraciones significativas.
Impresión: Secuelas de TBC de predominio en los lóbulos superiores y leves cambios fibrosos basales sin cambios Resolución de opacidades de aspecto inflamatorio visualizados en estudio anterior.